TC DE TÓRAX
HALLAZGOS: Tráquea y bronquios principales permebles. Se observa engrosamiento bronquial bilateral. Nódulo pulmonar solido de bordes lobulados, mide 14mm en segmento posterior del LSD (imagen 132), con densidad heterogénea sin uso de contraste, en algunas zonas en rango adiposo de hasta -31 UH. Enfisema de predominio paraseptal mayor en los lóbulos superiores. No se observa foco de condensación. Superficie pleural y pericárdica sin alteraciones. Grandes vasos mediastínicos de grosor normales. La carótida común izquierda emerge del tronco braquiocefalico derecho. Ateromatosis en la raíz aortica calcificadas. Corazón de tamaño normal. Linfonodos axilares prominentes. No se observan linfonodos mediastínicos aumentados de tamaño. Pequeña hernia hiatal. No se observan lesiones óseas infiltrativas evidentes. Cambios degenerativos en columna dorsal.
IMPRESIÓN: Nódulo pulmonar del LSD con aspecto de un hamartoma. Enfisema pulmonar. Ateromatosis aortica.